TC de tórax
Hallazgos: Vía aérea principal permeable. Leve neumotórax izquierdo, de similar cuantía que en examen previo. Ha disminuido significativamente el foco condensación y atelectasia del lóbulo superior izquierdo. Atelectasia parcial de los lóbulos inferiores, mayor a izquierda. Persisten opacidades lineales en vidrio esmerilado en el lóbulo superior derecho. Derrame pleural bilateral moderado, con algunos lóculos a izquierda, especialmente en la región basal, e imágenes hiperdensas en relación con la cisura mayor izquierda compatible con material de pleurodesis. Grandes vasos mediastínicos permeables y de calibre conservado. Corazón sin cambios. No se observa derrame pericárdico. Linfonodos mediastínicos y masa hiliar izquierda sin variaciones. Persiste la imagen masiforme central del lóbulo inferior izquierdo, descrita en examen previo. Esqueleto torácico sin lesiones destructivas.
Impresión: Derrame pleural bilateral moderado, loculado a izquierda. Leve neumotórax izquierdo. Disminución del foco condensación y atelectasia del lóbulo superior izquierdo. Resto sin variaciones significativas.